Hallazgos: Árbol tráqueo-bronquial principal permeable. Tubo endotraqueal a aprox. 3 cm de la carina. Grandes vasos mediastínicos de trayecto y calibre normal. Condensación y atelectasia del lóbulo superior derecho. No se observa derrame pleural. No se observa linfonodos mediastínicos aumentados de tamaño. Corazón de tamaño normal. Ateromatosis cálcica aórtica y de arterias coronarias. Fracturas costales bilaterales con formación de callo óseo.
Impresión: Atelectasia y condensación del lóbulo superior derecho. Fracturas costales bilaterales antiguas. Ateromatosis aórtica.